HALLAZGOS:
Examen técnicamente adecuado, con buena opacificación de la arteria pulmonar y sus ramas. Defecto de llene en la arteria para segmento basal posterior del lóbulo inferior derecho, con discreto dilatación de la arteria. Tronco de la arteria pulmonar de 21 mm de diámetro. Cámaras cardiacas de tamaño conservado, con relación VD/VI < 1. Grandes vasos mediastínicos de trayecto calibre conservados.. No se observan linfonodos mediastínicos aumentados de tamaño. Superficies pleurales y pericardio sin alteraciones. Árbol traqueo-bronquial principal permeable. No se observan imágenes de condensación ni nódulos de aspecto sospechoso. Cambio degenerativo de la columna dorsal. No se observan lesiones óseas traumáticas ni infiltrativas.

IMPRESIÓN DIAGNÓSTICA:
Tromboembolismo pulmonar de aspecto agudo, sin signos de sobrecarga ventricular derecha.